Informe de TC de tórax

Descripción de hallazgos:
Se logra adecuado contraste a nivel de arteria pulmonar y ramas segmentarias. Se observan defectos de llene y dilatación sugerentes de trombos agudos en ramas subsegmentarias de segmento basal anterior derecho, subsegmentarias del basal lateral derecho y del segmento lateral del lóbulo medio. Arteria pulmonar a nivel de la bifurcación de calibre normal, mide 22 mm. Cámaras cardiacas de tamaño normal, sin desviación de septo y con relación VD/VI menor a 1. Árbol tráqueo-bronquial principal permeable. Nódulos pulmonares sólidos (2) de 5 mm cada uno en LII. Leve enfisema paraseptal y centrolobulillar en ambos lóbulos superiores, mayor a derecha. No se observan focos de condensación. Aorta de calibre normal, con calcificaciones parietales. No se observa linfonodos mediastínicos aumentados de tamaño. Pericardio y pleura sin alteraciones.

Impresión diagnóstica:
Tromboembolismo pulmonar en múltiples ramas de nivel subsegmentario y distales. Nódulos pulmonares de aspecto indeterminado. Leve enfisema.